Informe de TC de tórax

Descripción de hallazgos:
Árbol tráqueo-bronquial principal permeable. Engrosamiento bronquial bilateral en los lóbulos inferiores. Pulmones bien insuflados, sin imágenes de condensación ni nódulos. No se observa derrame pleural. Grandes vasos mediastínicos de trayecto y calibre normal. Placa de ateroma calcificada en el arco aórtico. No se observa linfonodos mediastínicos aumentados de tamaño. Hernia hiatal por deslizamiento. Corazón de tamaño normal. Cambios degenerativos de columna dorsal.

Impresión diagnóstica:
Examen sin evidencias de enfermedad pulmonar intersticial. Signos inflamatorios bronquiales. Hernia hiatal por deslizamiento.